Descripción de hallazgos: Árbol traqueo-bronquial principal permeable. Parénquima pulmonar sin imágenes de condensación. Nódulo pulmonar de 3 mm en segmento superior del LII Varios nódulos en vidrio esmerilado bilaterales, el mayor de 6 mm en el segmento apicoposterior de LSI (imagen 56). Corazón de tamaño normal. No se observa derrame pericárdico. Tronco de la arteria pulmonar de calibre conservado. Restantes vasos mediastínicos de trayecto normales. Ateromatosis calcificada aortica y de sus ramas coronarias y supraaórticas. No se observan linfonodos mediastínicos aumentados de tamaño. Nódulos tiroideos hipodensos, de 17 mm a derecha y 10 mm a izquierda. No se observa derrame pleural. Esqueleto torácico sin lesiones óseas destructivas. Colelitiasis. Lesión hipodensa exofitica renal izquierda de 28 mm. de aspecto quístico.
Impresión: Nodulos pulmonares bilaterales en vidrio esmerilado, de aspecto indeterminado. Se sugiere controlar en 3 meses. Ateromatosis aortocoronaria. Nódulos tiroideos bilaterales. Colelitiasis.